Informe de TC de tórax
Descripción de hallazgos: Árbol traqueobronquial principal permeable. No se observan focos de condensación ni nódulos pulmonares sospechosos mayores de 5 mm. Algunas finas bandas atelectásicas subsegmentarias bibasales y de la língula. Superficie pleural y pericardio sin alteraciones. Corazón de tamaño aumentado. Sondas de marcapasos con electrodos en aurícula y ventrículo derechos. Calcificaciones de arterias coronarias y de la válvula aórtica. Leve aumento del diámetro de la aorta ascendente, mide hasta 39 mm de calibre. Placas de ateroma calcificadas en la aorta torácica y vasos supraaórticos. Linfonodos mediastínicos de tamaño normal. Esqueleto torácico sin lesiones óseas de aspecto agresivo. Gran hernia hiatal con ascenso de la unión gastro esofágica del fondo y cuerpo gástrico hacia el tórax. Lesión hepática de aspecto quístico de 29 mm. Hernia diafragmáticas posterolaterales bilaterales, con contenido adiposo.
Impresión diagnóstica: Cardiomegalia. Ateromatosis de la aorta torácica, arterias coronarias y vasos supraaórticos. Hernia hiatal. Hernias diafragmáticas bilaterales. Lesión hepática aspecto quístico.